Antecedentes clínicos: Bronquitis aguda.
Descripción de hallazgos: Tráquea y bronquios permeables. No se observan focos de condensación. Nódulo de 4 mm en el lóbulo inferior izquierdo (imagen 127). No se observa derrame pleural. Aorta torácica y arteria pulmonar de calibre conservado. Placas de calcio en la pared aórtica y arterias coronarias. Corazón de tamaño normal. No se observan adenopatías hiliares o mediastínicas. Linfonodos cervicales inferiores y axilares normales. Cambios degenerativos de columna dorsal.
Impresión diagnóstica: Pequeño nódulo pulmonar izquierdo inespecífico. Aterosclerosis aórtica y coronaria.